TC de tórax
Hallazgos: Árbol tráqueo-bronquial principal permeable. Grandes vasos mediastínicos de trayecto y calibre normal. Ateromatosis cálcica aórtica. Pulmones bien insuflados, con imágenes de condensación multifocales, bilaterales, de predominio periférico y en lóbulos inferiores. Algunas áreas de vidrio esmerilado parcheados de predominio periférico y en lóbulos superiores. Nódulo adosado de 4 mm en segmento apical del LSD. En relación a elementos de condensación hay bronquiectasias y bronquielectasias que indican fenómenos de organización. No se observa derrame pleural. Linfonodos paratraqueal derecho y prevascular aumentados de tamaño, de hasta 11 mm. Adenopatías hiliares bilaterales. Corazón de tamaño normal.
Impresión: Áreas de consolidación parcheadas bilaterales compatibles con neumonia organizada. Linfonodos mediastínicos e hiliares aumentados de tamaño. Ateromatosis cálcica aórtica.